Descripción de hallazgos: Examen técnicamente adecuado, con buena opacificación de la arteria pulmonar y sus ramas. No se observan defectos de llene en el árbol arterial pulmonar compatibles con trombos. Tronco de la arteria pulmonar de 22 mm de diámetro. Cámaras cardiacas de tamaño conservado, con relación VD/VI < 1. Ateromatosis coronaria. Grandes vasos mediastínicos de trayecto y calibre normal. No se observan linfonodos mediastínicos aumentados de tamaño. Superficies pleurales y pericardio sin alteraciones. Árbol traqueo-bronquial principal permeable. Mayor compromiso pulmonar con aumento de los focos en vidrio esmerilado parcheados de distribución periférica que comprometen todos los segmentos, asociados a mayor engrosamiento septal con patrón en "empedrado" y aparición de focos de condensación en segmentos posteriores de ambos lóbulos inferiores. Acuñamiento anterior del cuerpo vertebral T12, sin cambios.
Impresión diagnóstica: Examen sin evidencias de tromboembolismo pulmonar. Aumento del compromiso pulmonar multifocal. Ateromatosis coronaria. Acuñamiento anterior del cuerpo vertebral T12.